Tomografía computada de tórax
Hallazgos: Arbol traqueo-bronquial principal permeable. Persiste opacidad pulmonar plana, de aproximadamente 15 mm de diametro, en el segmento posterior del LSD, sin cambios respecto a examen previo. Persiste pequeño nodulo pulmonar periferico de 2 mm en el segmento anterior del LSD. Imagen redondeada de 15 mm, periférica, en la porción inferior de la língula, de aspecto atelectásico, sin cambios respecto a examen previo. Atelectasia subsegmentaria basal izquierda. Superficies pleurales y pericardio sin alteraciones. Corazón de tamaño normal. Grandes vasos mediastínicos de trayecto y calibre normales. Catéter venoso central subclavio derecho con su extremo en vena cava superior. Linfonodos mediastínicos de tamaño conservado. Reacción perióstica focal en el arco posterior de la sexta y septima costillas izquierdas por fenómenos reparativos.
Impresión: Opacidad pulmonar del LSD, estable respecto a examen previo, posiblemente de origen benigno. Pequeña atelectasia redonda y banda atelectásica subsegmentaria izquierdas, sin cambios respecto a examen previo.